DESCRIPCIÓN DE HALLAZGOS:
Tráquea y bronquios principales permeables y de calibre normal. Opacidades lineales de aspecto atelectásico basal posterior bilateral. No se observan focos de condensación ni nódulos. Superficies pleurales normales. Grandes vasos de configuración y calibre conservado. Corazón de tamaño normal. No se observan linfonodos hiliares o mediastínicos aumentados de tamaño.

IMPRESIÓN:
Bandas atelectásicas basales bilaterales. No se observan hallazgos sugerentes de neumonía.